Tomografía computada de tórax
Hallazgos: Adecuado contraste de la arteria pulmonar y sus ramas, no se observaron defectos de llenado compatibles con trombos. Tronco de la arteria pulmonar de calibre normal, mide 25 mm. Corazón de tamaño normal. No se observa derrame pericárdico. Tampoco derrame pleural ni adenopatías. Vía aérea principal permeable. Prácticamente se han resuelto los focos de condensación bilaterales, el compromiso pulmonar actualmente es similar en extensión pero corresponde a vidrio esmerilado y algunas bandas parenquimatosas. Catéter central periférico izquierdo con extremo distal en vena cava superior. Resto del examen sin nuevos hallazgos que consignar.
Impresión: Sin evidencias de tromboembolismo pulmonar. Disminución del compromiso pulmonar multifocal.